Hallazgos:
Tráquea y bronquios permeables. Engrosamiento bronquial bilateral. Persisten los focos de condensación de aspecto nodular bilaterales, los cuales en su mayoría presentan estabilidad en su tamaño, a excepción de un pequeño foco de condensación adyacente al de mayor tamaño en el lóbulo inferior derecho (imagen 200). También se ha agregado otro pequeño en el segmento anteromedial del lóbulo inferior izquierdo (imagen 194). Los focos de mayor tamaño se marginan por un tenue halo de vidrio esmerilado. Leve engrosamiento intersticial septal bilateral, sin cambios No se observan derrame pleural. Escaso líquido pericárdico. Extensas placas calcificadas en la pared aórtica y en vasos coronarios, sin cambios. Corazón de tamaño normal. No se han agregado adenopatías hiliares o mediastínicas. Esqueleto torácico sin lesiones destructivas o infiltrativas evidentes.

Impresión:
Persistencia de los pequeños focos de condensación bilaterales de aspecto infeccioso, los cuales en su mayoría se observan estables en tamaño, excepto por leve crecimiento de un pequeño foco de lóbulo inferior izquierdo y se ha agregado otro pequeño en el lóbulo inferior derecho. Resto sin cambios.